TC de tórax

Hallazgos:
Árbol tráqueo-bronquial principal permeable. Grandes vasos mediastínicos de trayecto y calibre normal. Imágenes reticulares con bronquioloectasias del lóbulo superior derecho sin cambios respecto a examen previo. Engrosamiento de septos interlobulillares y cisura del pulmón izquierdo con engrosamiento nodular de la pleura. Opacidades en vidrio esmerilado en base derecha de aspecto inflamatorio. Pulmones bien insuflados, sin imágenes de condensación ni nódulos mayores de 3mm. No se observa derrame pleural. No se observa linfonodos mediastínicos aumentados de tamaño. Corazón de tamaño normal. Leve derrame pericárdico similar a TC previo. Nódulo tiroideo sin cambios.

Impresión:
Examen sin cambios respecto a TC previo.